Hallazgos:
Árbol tráqueo-bronquial principal permeable. Engrosamiento bilateral de las paredes bronquiales con predominio central. Condensación y atelectasia en los segmentos superior y basales posterior y lateral del lóbulo inferior izquierdo, de mayor extensión en comparación con TC del 10-7-14. Condensación peribronquial y pequeñas áreas de relleno alveolar periféricas del lóbulo inferior derecho, y atelectasias subsegmentarias en los segmentos basales, de menor extensión que en estudio tomográfico previo. Opacidades en vidrio esmerilado bilaterales, la mayoría nodulares centrolobulillares, en lóbulo medio y língula y, en menor medida, en lóbulos superiores. Opacidad nodular sólida del segmento posterior del lóbulo superior derecho de 10 mm. La imagen nodular previamente descrita en el mismo segmento ha disminuido significativamente de tamaño. No se observa derrame pleural. Linfonodos paratraqueales inferiores derechos y subcarinales aumentados de tamaño hasta 10 mm de diámetro menor. Corazón de tamaño normal. Grandes vasos mediastínicos de trayecto y calibre normal. Placas calcificadas coronarias, aórticas, del tronco braquiocefálico y de la arteria subclavia izquierda.

Impresión diagnóstica:
Focos de condensación de lóbulos inferiores, de mayor extensión a izquierda y opacidades en vidrio esmerilado bilaterales, posiblemente en contexto inflamatorio-infeccioso. Linfonodos mediastínicos levemente aumentados de tamaño, sin cambios significativos. Ateromatosis aórtica, coronaria y de vasos supraaórticos.